Descripción de hallazgos:
Artefacto por movimiento respiratorio, que disminuye la calidad del estudio. Vía aérea principal permeable. Engrosamiento difuso de las paredes bronquiales. Varios nódulos y masas pulmonares sólidos bilaterales de distribución aleatoria, de contornos lobulados, la de mayor tamaño en el segmento basal anterior del lóbulo inferior derecho de 63 mm, contacta la superficie pleural. No se observa derrame pleural. Grandes vasos mediastínicos de calibre normal. Placas de ateroma calcificadas parietales aórticas. Corazón de tamaño conservado. Calcificaciones en arterias coronarias y en el anillo mitral, no se observa derrame pericárdico. No se observaron adenopatías. Sin lesiones óseas de carácter agresivo. Acentuados cambios degenerativos en columna cervical inferior. Calcificaciones de las partes blandas perihumerales derechas. Secuelas de fracturas costales derechas. Nódulo bien delimitado hipodenso en el tejido adiposo subcutáneo superficial de la región dorsal inferior, a nivel de la línea media, de 12 mm. Gran masa sólida renal izquierda, concordante con antecedente clínico.

Impresión:
Nódulos y masas pulmonares bilaterales compatibles con implantes secundarios. Ateromatosis aortocoronaria. Nódulo subcutáneo dorsal inferior, de naturaleza indeterminada.